TOMOGRAFÍA COMPUTADA DE TÓRAX

HALLAZGOS:
Vía aérea principal permeable. Divertículo traqueal posterolateral derecho superior. Múltiples focos parcheados de vidrio esmerilado periféricos y peribroncovasculares, con tenue engrosamiento septal constituyendo en algunas áreas un patrón "en empedrado", que comprometen todos los lóbulos pulmonares. Bandas subpleurales arciformes en lóbulos inferiores y lóbulo superior izquierdo. Incipientes pequeños focos de condensación periféricos a derecha. No se observa nódulos pulmonares sospechosos. No se identifica derrame pleural. Grandes vasos mediastínicos de trayecto y de calibre normal. Corazón de tamaño normal, no se observa derrame pericárdico. Calcificaciones en arterias coronarias. Linfonodos mediastínicos de tamaño normal. No se observa lesiones óseas de aspecto agresivo. Pequeña hernia hiatal por deslizamiento.

IMPRESIÓN:
Hallazgos altamente sugerentes de neumonía por COVID 19. Pequeña hernia hiatal. Ateromatosis coronaria.